Informe de TC de tórax
Descripción de hallazgos: Árbol tráqueo-bronquial principal de calibre conservado. Secreciones mucosas en traquea. Grandes vasos mediastínicos de trayecto y calibre normal. Banda atelectásica en el segmento anterior del LSD, asociado a dos pequeñas calcificaciones y bronquiectasias por tracción. No se observan sombras de condensación ni nódulos. No se observa derrame pleural. No se observa linfonodos mediastínicos aumentados de tamaño. Corazón de tamaño normal. Sonda transesofágica avanzada hasta abdomen.
Impresión diagnóstica: Atelectasia subsegmentaria cicatricial en LSD .